Tomografía computada de tórax
Descripción de hallazgos: El nódulo pulmonar de 7 mm del lóbulo superior derecho no presenta cambios (imagen 69). Engrosamientos pleuropulmonares en ambos lobulos superiores sin cambios. Corazón de tamaño normal. Pericardio fino. Grandes vasos mediastínicos de trayecto y calibre normales. No se observa linfonodos mediastínicos aumentados de tamaño. Tráquea y bronquios principales permeables. Pequeños nódulos hepáticos hipodensos de aspecto quístico.
Impresión: Nódulo pulmonar sólido apical derecho y engrosamientos pleuropulmonares sin variaciones.